Hallazgos:
Se logra adecuada opacificación de la arteria pulmonar y sus ramas principales. No se identifican defectos de llene en el árbol arterial pulmonar sugerentes de trombos. Corazón de tamaño normal, sin defectos de llene intracavitarios. Calcificaciones en vasos coronarios. Pulmones poco insuflados. Algunas secreciones en tráquea y bronquios principales. Importante progresión del engrosamiento bronquial segmentario y subsegmentario bilateral, con múltiples tapones mucosos segmentarios, con compromiso predominante en ambos lóbulos inferiores. Atelectasia segmentaria basal posterior derecha, posiblemente post obstructiva. En estudio previo, en adquisición con mayor espiración (post tos, seríe 3), se observa importante disminución del calibre de la vía aérea traqueo-bronquial, más evidente en bronquio fuente derecho. No se han agregado focos de condensación. Pequeño nódulo de 3 mm en lóbulo inferior derecho, sin cambios (imagen 148). No se observa derrame pleural ni pericárdico. No se han agregado adenopatías en mediastino. Resto sin variación.

Impresión:
Examen sin evidencias de tromboembolismo pulmonar. Compromiso inflamatorio de la vía aérea con múltiples tapones mucosos de predominio en lóbulos inferiores, que ha progresado significativamente respecto del control previo. Atelectasia segmentaria del lóbulo inferior derecho. Disminución del calibre traqueobronquial (en revisión de examen previo), que sugiere considerar traqueomalacia.